TC de tórax

Hallazgos:
Árbol tráqueo-bronquial principal permeable. Grandes vasos mediastínicos de trayecto y calibre normal. Pulmones bien insuflados, sin imágenes de condensación. Pequeños nódulos en los lóbulos superiores y segmentos superiores de 4 mm o menos. No se observa derrame pleural. No se observa linfonodos mediastínicos aumentados de tamaño. Corazón de tamaño normal. Placas de calcio en aorta y arterias coronarias. Hernia hiatal con contenido adiposo.

Impresión:
Pequeños nódulos pulmonares de naturaleza indeterminada. Hernia hiatal.